Informe de TC de tórax

Hallazgos:
Aorta torácica de calibre y trayecto conservados en todos sus segmentos. Placas de ateroma distribuidas principalmente en el cayado y aorta descendente, algunas de superficie irregular, de hasta 3 mm de grosor. Medidas de la aorta: Segmento Medida (mm) Anillo valvular aórtico 26 x 22 mm Porción sinusal 31 x 32 x 32 mm Unión sino-tubular 26 X 27 mm Aorta ascendente proximal 28 x 28 mm Aorta ascendente distal 27 x 28 mm Arco aórtico transverso 24 x 25 mm Arco aórtico distal 23 x 24 mm Istmo 27 x 28 mm Aorta descendente 23 x 24 mm Tronco de la arteria pulmonar de 25 mm de diámetro. Corazón de tamaño normal, sin cambios. Adenopatías mediastínicas subaórticas e hiliares derechas de hasta 11 mm, con mayor probablidad reactivas. No se observa derrame pleural ni pericárdico. Árbol traqueo-bronquial principal permeable. Tenue enfisema centrolobulillar. Patrón de retículo intralobulillar bilateral, de predominio periférico, que tiende a respetar las bases, mas atenuado pero de similar distribución que el estudio previo, asociado a pequeños nódulos centrolobulillares mal definidos, agrupados, de distribución parcheada. Los nódulos pulmonares de mayor tamaño descritos previamente han disminuido de manera importante su cantidad y tamaño, destacando un nódulo sólido de 3 mm en un área de vidrio esmerilado del segmento apical del LSD (imagen 124) Algunas pequeñas imágenes de aspecto quístico que se distribuyen en los lóbulos inferiores. No se identifican lesiones óseas torácicas traumáticas ni destructivas.

Impresión diagnóstica:
Aterosclerosis aórtica. Enfisema pulmonar. Enfermedad pulmonar intersticial, con mayor probabilidad relacionada al tabaco.